Informe de TC de tórax
Hallazgos: Examen técnicamente adecuado, con buena opacificación de la arteria pulmonar y sus ramas. No se observan defectos de llene en el árbol arterial pulmonar compatibles con trombos. Tronco de la arteria pulmonar de 34 mm de diámetro. Cámaras cardiacas de tamaño conservado, con relación VD/VI < 1. Calcificaciones en arterias coronarias y esclerosis cálcica de la válvula aórtica. Elongación de vasos supraaórticos y de la aorta torácica descendente. Aumento del diámetro de la aorta ascendente, que mide 48 mm y del segmento inicial de la aorta descendente, de 39 mm. Ateromatosis calcificada de vasos supraaórticos y de la aorta. Adenopatía paratraqueal inferior derecha de 11 mm. Superficies pleurales y pericardio sin alteraciones. Árbol traqueo-bronquial principal permeable. Opacidades en vidrio esmerilado de distribución predominantemente periférica, que comprometen en todos los lóbulos, de mayor extensión en el segmento apical del lóbulo superior derecho y en el lóbulo inferior izquierdo. No se observan focos de condensación ni nódulos pulmonares sospechosos. Esqueleto torácico sin lesiones de aspecto agresivo. En las porciones visibles del abdomen se identifica leve aerobilia y un quiste cortical renal derecho de 23 mm.
Impresión diagnóstica: Examen sin evidencias de tromboembolismo pulmonar. Hallazgos altamente sugerentes de neumonía por COVID 19. Adenopatía mediastínica. Dilatación del tronco de la arteria pulmonar. Dilatación de la aorta ascendente y descendente proximal. Ateromatosis aortocoronaria y de vasos supraaórticos. Leve aerobilia.